Descripción de hallazgos: Vía aérea principal permeable. No se observa focos de condensación. Nódulo pulmonar de 2 mm en el segmento basal lateral del lóbulo inferior derecho (imagen 191), presente en examen previo y sin cambios. Nódulos calcificados pulmonar bilaterales, el mayor de 7 mm en el segmento apical del lóbulo inferior izquierdo (imagen 120), benigno. Pequeña calcificación pleural de 5 mm basal izquierda, inespecífica. No hay derrame pleural. Corazón de tamaño normal. Grandes vasos del mediastino de calibre normal. Ateromatosis aórtica cálcica. Linfonodos mediastínicos de tamaño normal, algunos presentan calcificaciones. Esqueleto torácico sin lesiones traumáticas ni destructivas.
Impresión diagnóstica: Ateromatosis aórtica cálcica.